TC de tórax
Hallazgos: Árbol traqueo-bronquial principal permeable. Disminución de volumen pulmonar a derecha, con atelectasia parcial del lóbulo medio y lóbulo inferior derecho. Leve a moderado hidroneumotórax derecho, con contenido hiperdenso en el receso posterior, de aspecto hemático. Tubo pleural ingresando por la región intercostal anterior del mismo lado y extremo distal ubicado en el tercio superior y lateral del espacio pleural. Pulmón izquierdo sin alteraciones. Corazón de tamaño normal. Persiste el leve engrosamiento hiperdenso y derrame pericárdico. Adenopatías mediastínicas, la de mayor tamaño paratraqueal inferior derecha de 11 mm. También se observan adenopatías cervicales, la de mayor tamaño supraclavicular derecha de 17 mm, no presentan variaciones significativas en comparación con estudio previo. Grandes vasos mediastínicos de calibre y trayecto normales Cambios degenerativos multisegmentarios de la columna dorsal. Enfisema de partes blandas que compromete la región cervical axilar y toracoabdominal a derecha. Aumento de tamaño del hígado.
Impresión: Moderado hidroneumotórax y enfisema de partes blandas derechos, en contexto de procedimiento reciente. Leve engrosamiento y derrame pericárdico. Adenopatías mediastínicas y cervicales, sin cambios.